Descripción de hallazgos:
Insuficiencia cardíaca congestiva, insuficiencia renal aguda sobre crónica, enfermedad poliquística, hidroureteronefrosis sin causa. Hallazgos. Examen limitado por artefacto de movimiento respiratorio. Vía aérea principal permeable. No se observa focos de condensación. Atelectasia de los segmentos basales posterior y lateral del lóbulo izquierdo. Leve enfisema pulmonar centrolobulillar y paraseptal. Derrame pleural bilateral leve. Mínimo engrosamiento septal liso pulmonar bibasal. Nódulo calcificado en el lóbulo medio, benigno. No se observa nódulos de carácter sospechoso. Grandes vasos mediastínicos de calibre conservado. Calcificaciones parietales aórticas y en troncos supraaórticos. Corazón aumentado de tamaño, con dilatación de las aurículas. Calcificación en arterias coronarias. Leve derrame pericárdico. No se observaron adenopatías. Sin lesiones óseas de carácter agresivo. Secuelas de fracturas costales anteriores derechas.

Impresión diagnóstica:
Leve derrame pleural bilateral y leve derrame pericárdico. Atelectasia basal izquierda. Ateromatosis aortocoronaria. Dilatación biauricular. Enfisema pulmonar.